DESCRIPCIÓN DE HALLAZGOS:
Vía aérea principal permeable. Traqueostomía bien posicionada. Ha disminuido la condensación - atelectasia del lóbulo inferior derecho y prácticamente se ha resuelto la del lóbulo medio. Atelectasia - condensación de gran parte del lóbulo inferior izquierdo. También han disminuido discretamente el compromiso micronodular pulmonar bilateral. Han aparecido opacidades en vidrio esmerilado peribroncovasculares en el pulmón derecho y leve engrosamiento septal liso, que pueden reflejar congestión. No se observa neumotórax. Ha disminuido el derrame pleural a derecha, engrosamiento difuso y realce de las hojas pleurales. El derrame pleural izquierdo loculado de similar cuantía, también la pleura presenta engrosamiento y realce difuso y algunas burbujas de gas en su espesor, menores que en estudio previo,

IMPRESIÓN:
El derrame pleural izquierdo se extiende al plano muscular de la pared torácica lateral izquierda, lo que no ha variado. Adenopatías mediastínicas sin cambios, de centro hipodenso. Resto del estudio sin cambios significativos.